TOMOGRAFÍA COMPUTADA DE TÓRAX

DESCRIPCIÓN DE HALLAZGOS:
Se logra adecuado contraste a nivel de arteria pulmonar y ramas segmentarias. No se observan defectos de llene sugerentes de trombos. Arteria pulmonar a nivel de la bifurcación de calibre normal. Cámaras cardiacas de tamaño normal, sin desviación de septo y con relación VD/VI menor a 1. Árbol tráqueo-bronquial principal permeable. Grandes vasos mediastínicos de trayecto y calibre normal. Algunas placas de ateromatosis aórtica. Pulmones bien insuflados, sin imágenes de condensación ni nódulos mayors a 3 mm. Leve enfisema paraseptal y centrolobulillar. Banda atelectásica en el segmento lingular. No se observa derrame pleural. No se observa linfonodos mediastínicos aumentados de tamaño.

IMPRESIÓN:
Examen negativo para tromboembolismo pulmonar. Leve enfisema paraseptal y centrolobulillar Banda atelectásica en el segmento lingular, la que corresponde a la opacidad descrita en radiografía de tórax. (30-07-2012)